TC de tórax
Descripción de hallazgos: Vía aérea central permeable. No se observa imágenes de condensación. Nódulo calcificado de 2 mm en el segmento anterior del lóbulo superior derecho, benigno. Nódulo sólido adosado a vaso de 5 mm en el segmento lateral del lóbulo medio (imagen 175). Nódulo de 4 mm en el segmento basal lateral del lóbulo inferior izquierdo (imagen 235). Atelectasia subsegmentaria en la língula. Corazón de tamaño normal. Superficies pleurales y pericardio sin alteraciones. Linfonodos mediastínicos de tamaño normal. Escaso tejido tímico en el mediastino anterior. Tiroides de tamaño normal. Nódulo de 7 mm en el lóbulo tiroideo izquierdo y nódulo con calcificaciones en el lóbulo derecho de 9 mm. Esqueleto torácico sin lesiones traumáticas ni infiltrativas evidentes.
Impresión: Pequeños nódulos pulmonares bilaterales, inespecíficos. Nódulos tiroideos.